Tomografía computada de tórax
Hallazgos: Vía aérea principal permeable. Algunas bronquiectasias cilíndricas en el lóbulo medio. Ascenso de la cúpula frénica derecha. No se observa focos de condensación ni nódulos de carácter sospechoso. Opacidades en vidrio esmerilado bibasales que se resuelven completamente en adquisición en prono. No se observa signos de enfermedad intersticial. No se observa derrame pleural. Calcificación pleural de 4 mm basal derecha. Tiroides aumentada de tamaño, con nódulos hipodensos bilaterales. Grandes vasos mediastínicos de calibre normal. Corazón de tamaño normal, no se observa derrame pericárdico. No se identificaron adenopatías ni lesiones óseas destructivas.
Impresión diagnóstica: Bocio nodular. Bronquiectasias del lóbulo medio.